Tomografía computada de tórax

Descripción de hallazgos:
Examen técnicamente limitado por artefacto de movimiento. Vía aérea central permeable. En el segmento ápico-posterior del lóbulo superior izquierdo se identifica una masa de 36 x 43 x 42 mm, cavitada, de bordes espiculados, que presenta una pared de hasta 17 mm de grosor, la que realza en forma heterogénea con contraste, con signos de invasión de la pared torácica adyacente (osteolisis de margen ínfero-medial de la tercera costilla). Se observan dos pequeños nódulos en segmento anterior del lóbulo superior izquierdo que miden 5 y 3 mm. Extenso enfisema centrolobulillar y paraseptal con bulas de hasta 32 mm apicales izquierdas. No se observa derrame pleural ni neumotórax. Grandes vasos mediastínicos de trayecto y calibre normales. Leve ateromatosis cálcica a nivel del arco aórtico. Corazón de tamaño normal. No se observa derrame pericárdico. Adenopatías agrupadas en la ventana aortopulmonar con algunas áreas hipodensas que en conjunto miden 30 x 16 mm. Nódulo suprarrenal derecho de 19 x 9 mm. Dilatación de la vía biliar extrahepática de hasta 7 mm. Dilatación focal del conducto pancreático principal parcialmente visible en este estudio.

Impresión diagnóstica:
Masa pulmonar cavitada de aspecto neoplásica, con invasión de la pared torácica y adenopatías mediastínicas ipsilaterales. Pequeños nódulos pulmonares ubicados en el mismo lóbulo que la masa descrita. Extenso enfisema pulmonar. Nódulo suprarrenal derecho que se sugiere estudiar en forma dirigida, considerar en el diagnóstico diferencial implante secundario. Dilatación de la vía biliar extrahepática y conducto pancreático principal parcialmente visualizado en este estudio, sin identificar un factor obstructivo evidente, que se sugiere evaluar en forma dirigida. Leve ateromatosis aórtica.